TC de tórax
Descripción de hallazgos: Árbol tráqueo-bronquial principal permeable. No se observa focos de condensación ni nódulos de aspecto sospechoso. Linfonodo intrapulmonar en el segmento superior del LID, sin cambios. Superficies pleurales y pericardio sin alteraciones. Corazón de tamaño normal. Grandes vasos mediastínicos de trayecto y calibre normales. Tronco de la arteria pulmonar de calibre normal. No se observa linfonodos mediastínicos aumentados de tamaño. Esqueleto torácico sin lesiones destructivas. Reservorio de quimioterapia en la región pectoral derecha, con extremo distal insinuado en la aurícula derecha.
Impresión diagnóstica: Sin signos de diseminación en el tórax de primario conocido.